TC de tórax
Hallazgos: Adecuado contraste de arteria pulmonar y ramas principales. No se observa defecto de llene sugerentes de trombos. Tronco de la arteria pulmonar mide 27 mm. Corazón globalmente aumentado de tamaño, con crecimiento de cavidades derechas. Aorta de calibre conservado, alongada y con placas de ateromas parcialmente calcificadas parietales. Elongación de tronco arterial braquio cefálico. No se observa Linfonodos mediastinicos ni hiliares mayores de 10 mm. No se observa focos de condensación. Bandas atelectásicas en lóbulos inferiores. Vía aérea principal permeable. No se observa derrame pleural ni neumotórax.
Impresión: Examen sin evidencias de trombo embolismo pulmonar. Cardiomegalia con crecimiento de cavidades derechas. Anteromatosis cálcica aórtica.